Hallazgos:
Tráquea y bronquios principales permeables. No se identifican focos de condensación ni nódulos pulmonares. No se observa derrame pleural ni pericárdico. Corazón de tamaño normal. Grandes vasos mediastínicos permeables y de calibre conservado. No se identifican linfonodos mediastínicos mayores a 10 mm. Nódulo tiroideo derecho de 15 mm. No se observan lesiones óseas traumáticas ni destructivas.

Impresión diagnóstica:
Examen sin evidencia de diseminación torácica actual.